Tomografía computada de tórax

Hallazgos:
Tráquea y bronquios principales permeables y de calibre normal. En el parénquima se observan múltiples nódulos pulmonares, no mayores de 4 mm, en mayor número en el pulmón derecho. No se observan focos de condensación. Superficies pleurales normales. En la cisura mayor derecha se observa una formación nodular de 1.4 cm, con aspecto de una adenopatía. Adenopatías hiliares derechas, de aspecto homogéneo, confluentes, que rodean las estructuras bronquiales y vasculares. También se observan adenopatías paratraqueales y subcarinal. En la región hiliar izquierda no se observan adenopatías. Corazón de tamaño normal. Pericardio sin alteraciones. Esófago de calibre y pared de grosor conservado. Grandes vasos de configuración y calibre normal. Glándulas suprarrenales normales. Disminución de la densidad del parénquima hepático, compatible con esteatosis. Planos óseos musculares y adiposos de la pared torácica de aspecto tomográfico normal.

Impresión:
Adenopatías hiliares derechas y mediastínicas. Nódulos pulmonares bilaterales. Se sugiere descartar una enfermedad neoplásica.